Tomografía computada de tórax

Hallazgos:
Examen técnicamente suficiente, con buena opacificación de la arteria pulmonar y sus ramas principales, aunque con menor opacificación de las ramas más distales. Defectos de llene de bifurcaciones de arterias segmentarias basales de ambos lóbulos inferiores, puede corresponder a falta de homogeinización del contraste, impresiona menos posible que corresponda a trombos. El tronco de la arteria pulmonar mide 32 mm de diámetro. Cámaras cardíacas aumentadas de tamaño en forma global, con relación VD /VI menor a 1. No se observa derrame pericárdico. Escasas calcificaciones coronarias. Calcificaciones en el plano valvular mitral. Ateromatosis calcificada de vasos supraaórticos, arco aórtico, aorta descendente y abdominal. Restantes grandes vasos mediastínicos sin alteraciones. No se identifican linfonodos mediastínicos mayores a 10 mm. Leve a moderado derrame pleural bilateral, no loculado. Árbol traqueobronquial principal permeable. Tenue vidrio esmerilado de predominio peribroncovascular bilateral, asociado a escaso engrosamiento septal liso bibasal. Focos de condensación - atelectasia en los segmentos basales posteriores de ambos lóbulos inferiores. Estructura ósea sin lesiones de aspecto agresivo. Leve acuñamiento anterior del cuerpo vertebral de T3. Adenopatías axilares bilaterales de hasta 11 mm. En las porciones visibles del abdomen se identifica leve ascitis y signos de daño hepático crónico. Edema difuso del tejido celular subcutáneo de la pared toracoabdominal.

Impresión:
Examen sin evidencias categóricas de tromboembolismo pulmonar. Defectos de llene de bifurcaciones de arterias segmentarias basales de ambos lóbulos inferiores, puede corresponder a falta de homogeinización del contraste, impresiona menos posible que corresponda a trombos. Correlacionar con exámenes de laboratorio y controlar. Dilatación del tronco de la arteria pulmonar. Focos de condensación - atelectasia bibasales que pudiese tener un origen inflamatorio - Infeccioso o congestivo dentro de otras posibilidades. Signos de congestión pulmonar leve. Leve a moderado derrame pleural bilateral. Cardiomegalia global. Ateromatosis aortocoronaria y de vasos supraaórticos. Acuñamiento anterior del cuerpo vertebral de T3. Adenopatías axilares bilaterales, inespecíficas. Daño hepático crónico y leve ascitis.